Informe de TC de tórax

Hallazgos:
Examen técnicamente adecuado, con buena opacificación de la arteria pulmonar y sus ramas. Defecto de llene para rama de segmentos basales posterior y lateral del lóbulo inferior derecho, compatible con trombos. Tronco de la arteria pulmonar de 27 mm de diámetro. Cámaras cardiacas de tamaño conservado, con relación VD/VI < 1. Leve derrame pericárdico. Grandes vasos mediastínicos de trayecto y calibre normales. No se observan linfonodos mediastínicos aumentados de tamaño. Moderado derrame pleural a derecha y leve a izquierda. Árbol traqueo-bronquial principal permeable. Pulmones sin imágenes de condensación ni nódulos de aspecto sospechoso. Atelectasia pasiva del lóbulo inferior derecho. Esqueleto torácico sin lesiones óseas traumáticas ni infiltrativas evidentes.

Impresión:
Tromboembolismo pulmonar para ramas segmentarias del lóbulo inferior derecho, sin signos de sobrecarga ventricular derecha. Moderado derrame pleural derecho y leve a izquierda. Leve derrame pericárdico.